Hallazgos:
Artefacto de movimiento respiratorio, que degrada la calidad del estudio. Vía aérea principal permeable. No se observa focos de condensación ni nódulos pulmonares mayores de 4 mm. Pequeña imagen quística apical del pulmón izquierdo de 8 mm, sin cambios. No se observa derrame pleural. Grandes vasos mediastínicos permeables. Corazón de tamaño normal. Linfonodos mediastínicos de tamaño normal. Dilatación del esófago torácico, con contenido líquido y gas en su lumen. Esqueleto torácico sin lesiones destructivas. Placas de ateroma parcialmente calcificadas parietales aórticas.

Impresión:
Sin evidencias de diseminación de enfermedad de base.